Tomografía computada de tórax
Descripción de hallazgos: Artefacto movimiento. Vía aérea central principal permeable. No se observan imágenes de condensación. Los nódulos pulmonares de vidrio esmerilado de ambos lóbulos superiores persisten de similar tamaño que en estudio previo (imágenes 54 y 99) ambos de 5 mm. Los nódulos sólidos calcificados de 4 mm en segmentos basal lateral del lóbulo inferior derecho (imagen 207) y de 3 mm en el lóbulo superior izquierdo (imagen 107), permanecen sin cambios. No se han agregado nuevos nódulos pulmonares de aspecto sospechoso. Superficies pleurales y pericardio sin alteraciones. Corazón de tamaño normal. Grandes vasos mediastínicos de calibre y trayecto conservado, permeables. Tronco de la arteria pulmonar de 22 mm de diámetro. No se observan linfonodos mediastínicos aumentados de tamaño. No se identifican lesiones óseas traumáticas ni destructivas en el esqueleto torácico.
Impresión diagnóstica: Los nódulos pulmonares sub-sólidos y sólidos permanecen estables.